TOMOGRAFÍA COMPUTADA DE TÓRAX

HALLAZGOS:
Persisten nódulos y masas pulmonares cavitadas comprometiendo todos los lóbulos pulmonares. En general, las lesiones han disminuido de tamaño., salvo las cavitadas del lóbulo superior derecho que no presentan cambios significativos. No han aparecido lesiones pulmonares nuevas. Remisión prácticamente completa del foco de condensación del lóbulo inferior izquierdo. Tenue aumento difuso de la densidad de ambos pulmones, en vidrio esmerilado, sin cambios. Desaparición del derrame pleural. Grandes vasos mediastínicos de trayecto conservado. Persiste dilatación del tronco de la arteria pulmonar, que mide 37mm. Corazón aumentado de tamaño. Derrame pericárdico de menor magnitud. Linfonodos mediastínicos e hiliares menores a 10mm. Línea venosa subclavia derecha, con su extremo ubicado a nivel de la vena cava superior Lesiones hipodensas esplénicas, sin variación.

IMPRESIÓN:
Control de aspergilosis invasiva con masas cavitadas y nodulos pulmonares bilaterales de menor tamaño. No hay nuevas lesiones.